TC de tórax
Descripción de hallazgos: Tráquea y bronquios permeables, de calibre normal. Parénquima pulmonar sin focos de condensación ni nódulos sospechosos. No se observa derrame pleural. Grandes vasos del mediastino de trayecto y calibre conservado. Placas de ateroma en la pared aórtica y arterias coronarias. Corazón de tamaño normal. En el territorio vascular pulmonar no se observan defectos de llene que sugieran trombo. Linfonodos mediastínicos e hiliares de tamaño normal. Deformidad del tórax secundario a una cifoescoliosis, con cambios degenerativos de columna dorsolumbar. No se observan procesos destructivos. En la pared torácica los planos musculares y adiposos tienen características normales.
Impresión diagnóstica: Aterosclerosis aórtica y coronaria. Cifoescoliosis. Cambios degenerativos de columna dorsolumbar.